TOMOGRAFÍA COMPUTADA DE TÓRAX
HALLAZGOS: Tubo traqueal bien posicionado. Tráquea y bronquios principales permeables. Persiste extensa consolidación con broncograma aéreo de ambos lóbulos inferiores, ha aumentado el grado de consolidación en la língula, donde ha aparecido una cavidad de contenido aéreo. En los lóbulos superiores han aumentado levemente los focos de consolidación periféricos. Persiste la dilatación de la arteria pulmonar. Corazón de tamaño conservado. Calcificación severa de arterias coronarias y leve del arco aórtico. Derrame pleural bilateral de escasa cuantía con engrosamiento difuso y algunas calcificaciones de la pleura. En las imágenes disponibles de abdomen superior se incluye parcialmente el conglomerado de adenopatías retroperitoneales ya descrito en estudios previos. En el esqueleto visible se ve pequeñas lesiones líticas de clavículas, costillas y esternón y lesiones escleróticas vertebrales.
IMPRESIÓN DIAGNÓSTICA: Extensas consolidaciones pulmonares bilaterales de predominio en lóbulos inferiores, que han aumentado con respecto control previo especialmente a nivel de la língula. Ha aparecido algunas cavidades de contenido aéreo. Derrame pleural bilateral de escasa cuantía, con signos de organización. Ateromatosis aórtica y coronaria. Conglomerado de adenopatías retroperitoneales de aspecto neoplásico. Compromiso del esqueleto en el contexto de su enfermedad de base.